Informe de TC de tórax
Descripción de hallazgos: Árbol tráqueo bronquial principal permeable. Escasas imágenes de enfisema. No se observa focos de condensación. Nódulo subsólido de 6 mm, con parte sólida parte sólida de 2 mm en el segmento apical del LSD (imagen 38). Pequeño nódulo yuxtacisural de 3 mm. (imagen 133), benigno. Superficies pleurales y pericardio sin alteraciones. Corazón de tamaño normal. Grandes vasos mediastínicos de calibre y trayecto habituales. No se identifican linfonodos mediastínicos aumentados de tamaño. Esqueleto torácico sin lesiones infiltrativas.
Impresión diagnóstica: Leve enfisema pulmonar. Nódulo subsólido con componente sólido en el lóbulo superior derecho, de naturaleza indeterminada, se sugiere control entre 3 y 6 meses.